Tomografía computada de tórax

Hallazgos:
Vía aérea principal permeable. No se observa focos de condensación ni nódulos pulmonares mayores a 4 mm. Se han resuelto las opacidades en vidrio esmerilado del lóbulo superior derecho. Grandes vasos mediastínicos permeables y de calibre normal. Placas de ateroma hipodensas parietales aórticas. Corazón de tamaño normal. Calcificaciones coronarias. No se observa derrame pericárdico. Calcificaciones en el plano valvular aórtico. Linfonodos mediastínicos de tamaño normal. Signos de esófago - entero anastomosis. Esqueleto torácico sin lesiones destructivas.

Impresión diagnóstica:
Sin evidencia de diseminación secundaria. Ateromatosis aortocoronaria.